Informe de TC de tórax
Descripción de hallazgos: Árbol traqueo-bronquial principal permeable. Pulmones adecuadamente insuflados, sin imágenes de condensación ni nódulos. Superficies pleurales y pericardio sin alteraciones. Corazón de tamaño normal. Grandes vasos mediastínicos de trayecto y calibre normales. El tronco de la arteria pulmonar mide 24mm. No se observan linfonodos mediastínicos aumentados de tamaño. Timo de tamaño normal para la edad. Esqueleto torácico sin lesiones. Adenopatías axilares bilaterales de hasta 24mm.
Impresión: Adenopatías axilares bilaterales.